Informe de TC de tórax
Hallazgos: La arteria pulmonar y sus ramas presentan adecuada opacificación tras la administración de medio de contraste. No se identifica defectos de llenados endoluminales sugerentes de trombos. El tronco de la arteria pulmonar mide 31 mm de diámetro. La relación ventrículo izquierdo-derecho es mayor a 1. Cardiomegalia. Leve derrame pericárdico. Aorta y sus ramas principales de calibre conservado, permeables. No se observa linfonodos mediastínicos mayores de 10 mm de diámetro. Foco de condensación que compromete parcialmente los segmentos basales del lóbulo inferior derecho. Banda atelectásica en los segmentos basales del lóbulo inferior izquierdo. Pequeño quiste de 12 mm en el segmento apicoposterior del lobulo superior izquierdo. Leve derrame pleural bilateral.
Impresión: Examen negativo para TEP. Foco de condensación en el lóbulo inferior derecho de acuerdo a lo descrito. Leve prominencia del tronco de la arteria pulmonar asociado a dilatación del ventrículo derecho, en el contexto de hipertensión pulmonar. Leve derrame pericárdico.